Hallazgos:
Contraste adecuado de la arteria pulmonar y sus ramas. Tronco de la arteria pulmonar de calibre normal. No se observa defectos de llene sugerentes de trombo. Cámaras cardiacas de tamaño normal. Relación ventrículo derecho- ventrículo izquierdo menor a uno. Árbol traqueobronquial principal se observa permeable. No se observan focos de condensación, neumotórax o derrame pleural. Opacidad nodular inespecífico en segmento lingular inferior izquierdo. No se observan linfonodos mediastínicos aumentados de tamaño. Tiroides de estructura heterogénea. Pequeños linfonodos peitiroideos levemente aumentados de tamaño.

Impresión:
Examen negativo para tromboembolismo pulmonar. Pequeña opacidad nodular basal izquierda inespecífica.